Tomografía computada de tórax

Hallazgos:
Tráquea y bronquios principales permeables. Tubo de traqueostomía bien situada. El foco de condensación cavitado localizado en segmento anterior del lóbulo superior derecho ha disminuido de tamaño en comparación al estudio anterior. Los restantes focos de condensación bilaterales sin cambio, no se observan nuevos focos de condensación. Persiste el engrosamiento septal liso pulmonar bilateral. Derrame pleural izquierdo leve, con signos de loculación en el segmento apicoposterior del lóbulo superior. Atelectasia del segmento basal posterior del lóbulo inferior izquierdo y segmento basal lateral, de leve mayor tamaño. Aumento del diámetro del tronco pulmonar, mide 37 mm. Adenopatía retrotraqueal de 11 mm. Resto del examen sin cambios que consignar.